Informe de TC de tórax

Hallazgos:
Arbol tráqueo bronquial principal permeable. Pulmones adecuadamente insuflados. Se observan opacidades en vidrio esmerilado difusas y nódulos centrolobulillares, bilaterales, con áreas de atrapamiento aéreo en todos los lóbulos, asociado a opacidades lineales reticulares peribroncovasculares con bronquiectasias por tracción. Superficies pleurales y pericardio sin alteraciones. Corazón aumentado de tamaño a expensas de ambas aurículas. No se observan engrosamientos pericárdicos visibles en el examen. Grandes vasos mediastínicos de trayecto y calibre normales, hay algunas calcificaciones ateromatosas del arco aórtico y algunas ramas de la arteria pulmonar y de la válvula mitral. El tronco de la arteria pulmonar mide 29 mm. Se observan adenopatías mediastínicas en la región subcarinal, algunas calcificadas, la de mayor tamaño mide 15 mm. en su diámetro menor. No se observan lesiones óseas destructivas en el esqueleto torácico. Fenómenos de espondilosis. Incidentalmente se observan cálculos en vesícula biliar.

Impresión diagnóstica:
Enfermedad pulmonar difusa fibrosante inconsistente para UIP, com predominio de opacidades y nódulos en vidrio esmerilado. Considerar neumonitis por hipersensibilidad en etapa crónica. Adenopatías mediastínicas. Crecimiento auricular bilateral. Colelitiasis.